Hallazgos: El árbol traqueo principal se observa permeable. Las estructuras vasculares mediastínicas no presentan alteraciones. Ganglios calcificados subcarinales e hiliares izquierdos. También se observa algunos linfonodos calcificados aortopulmonares y paratraqueales izquierdos. Calcificaciones en arterias coronarias. Cámaras cardíacas de tamaño normal. Pequeños nódulos pulmonares calcificados bilaterales de aspecto benigno. Nódulo de 7 mm de diámetro con calcificación central, en el segmento ápico posterior del lóbulo superior. Nódulo de 7 mm de diámetro subpleural en el segmento basal posterior del lóbulo inferior derecho. izquierdo. Adyacente a él se identifica otros dos pequeños nódulos no mayores de 3 mm de diámetro no calcificados. Nódulo de 2 mm de diámetro en el segmento ápico posterior del lóbulo superior izquierdo. Nódulo de 5 mm de diámetro, de contornos irregulares, en el segmento ápico posterior del lóbulo superior izquierdo. Nódulo de 4 mm de diámetro en el segmento ápico posterior del lóbulo superior izquierdo, cercano al hilio. Nódulo de 4 mm en el segmento anterior del lóbulo superior izquierdo. Nódulo de 3 mm de diámetro, en el segmento anterior del lóbulo superior derecho. Dos focos de atenuación en vidrio esmerilado en el segmento apical del lóbulo superior derecho, uno de ellos subpleural de aproximadamente 14 mm de diámetro y otro en situación más central de aproximadamente 9 mm de diámetro, este último de configuración parcialmente nodular y otro de aproximadamente 9 mm de diámetro en el segmento ápico posterior del lóbulo superior izquierdo.
Impresión: Nódulos pulmonares calcificados de aspecto benigno. Nódulos pulmonares no calcificados de naturaleza indeterminada. No es posible comparar con examen previo, dado que los cortes no coinciden.